Hallazgos: Tráquea y bronquios principales permeables y de calibre normal. Secreciones en el lumen traqueal. Pequeños granulomas calcificados en el parénquima pulmonar. No se observan focos de condensación. Superficies pleurales normales. Grandes vasos de configuración y calibre conservado. Ateromatosis aórtica y de arterias coronarias. Corazón aumentado de tamaño. No se observan linfonodos hiliares o mediastínicos aumentados de tamaño.
Impresión: Examen sin evidencias de diseminación secundaria intratorácica. Ateromatosis aórtica y de arterias coronarias. Cardiomegalia.